Informe de TC de tórax
Hallazgos: Nódulo paracisural derecho de 4 mm (imagen 88), sin cambios. Persisten dos nódulos pulmonares en el segmento basal lateral del lóbulo inferior izquierdo de 4 y 7 mm (imagen 123), este último con pequeño broncograma aéreo, sin cambios respecto a examen previo. Nódulo calcificado en lóbulo superior izquierdo, de aspecto benigno, sin cambios. Persisten sin cambios tenues opacidades reticulares periféricas derechas, especialmente en el lóbulo inferior, con algunos pequeños nódulos calcificados. No se observa derrame pleural ni neumotórax Corazón de tamaño normal, pericardio fino. Grandes vasos mediastínicos de trayecto y calibre normales. Calcificaciones coronarias y en pared aórtica, sin cambios. No se observa linfonodos mediastínicos aumentados de tamaño. Esqueleto torácico sin lesiones traumáticas ni infiltrativas
Impresión diagnóstica: Nódulos pulmonares bilaterales, sin cambios al comparar con estudio anterior.